TC de tórax
Hallazgos: Árbol traqueo-bronquial principal permeable. Pulmones sin imágenes de condensación. Cambios postquirúrgicos de lobectomía superior derecha. Pequeños nódulos pulmonares periféricos bilaterales de hasta 4 mm, sin cambios. No se observa aparición de otros nódulos. Superficies pleurales y pericardio sin alteraciones. No se observa derrame pleural ni neumotórax. Corazón de tamaño normal. Grandes vasos mediastínicos de trayecto y calibre normales. No se observan linfonodos mediastínicos aumentados de tamaño. Esqueleto torácico sin lesiones traumáticas ni destructivas. Cambios degenerativos en columna dorsal. Reservorio para quimioterapia en la región pectoral anterior izquierda con extremo distal en tronco venoso braquiocefálico izquierdo.
Impresión: Pequeños nódulos pulmonares bilaterales de naturaleza indeterminada, sin cambios.